Informe de TC de tórax
Hallazgos: Examen con artefacto de movimiento. Árbol traqueo-bronquial principal permeable. Atelectasias bibasales subsegmentarias de mayor magnitud a derecha. No se identifica imágenes de condensación ni nódulos mayores de 6 mm Mínimo derrame pleural derecho. Corazón de tamaño normal. Pericardio sin alteraciones Grandes vasos mediastínicos de trayecto y calibre normales. No se observan linfonodos mediastínicos aumentados de tamaño. Adenopatía axilar derecha de 11 mm de diámetro menor. Esqueleto torácico visible sin lesiones traumáticas ni destructivas evidentes.
Impresión diagnóstica: Atelectasias bibasales subsegmentarias de predominio derecho. Mínimo derrame pleural derecho. Adenopatía axilar derecha inespecífica.